TOMOGRAFÍA COMPUTADA DE TÓRAX

HALLAZGOS:
Secreciones en el lumen traqueal. Neumotórax derecho leve. Hay tubo de drenaje pleural ingresando por la región antero-lateral con extremo a la altura de la ventana aorto pulmonar bien situado en la cavidad pleural. Condensación del lóbulo inferior y lóbulo medio asociado a disminución de volumen. Leve derrame pleural. Opacidades de aspecto atelectásico en la región posterior del pulmón izquierdo. En las regiones apicales no se observan evidentes bulas en ninguno de los dos ápices. Grandes vasos de configuración y calibre conservado. Corazón de tamaño normal. No se observan linfonodos hiliares o mediastínicos aumentados de tamaño. Discreto enfisema mediastínico.

IMPRESIÓN:
Neumotórax derecho en tratamiento. Condensación del lóbulo medio y lóbulo inferior derecho asociado a disminución de volumen.